TC de tórax

Hallazgos:
Tráquea y bronquios principales permeables, con engrosamiento difuso de la pared bronquial. Algunas secreciones mucosas en segmentos basales derechos. En el lóbulo superior izquierdo ha reaparecido una imagen de partes blandas de aspecto neoplásico infiltrativo, de ubicación central que rodea las estructuras broncovasculares e invade el tejido adiposo del mediastino. Presenta un grosor de hasta 30 mm y se extiende por la superficie pleural hacia anterior, la que presenta un grosor de hasta 9 mm. En el parénquima adyacente persiste una imagen parenquimatosa en banda, de aspecto atelectásico. Han aparecido opacidades en vidrio esmerilado derechas de predominio superior y un nódulo pulmonar de 3 mm (imagen 119) Atelectasias subsegmentarias en lóbulo inferior izquierdo, sin cambios. Ha disminuido engrosamiento bronquial en este lóbulo. Derrame pleural izquierdo leve, loculado, de similar cuantía, con realce de la pleura y opacidades densas en su espesor. No se observa derrame pleural derecho. Corazón de tamaño normal. Engrosamiento pericárdico de hasta 9 mm, pequeña cantidad de líquido pericárdico. Grandes vasos mediastínicos de trayecto y calibre normal. El tronco de la arteria pulmonar mide 25 mm. No se observan defectos de llene en las ramas de la arteria pulmonar compatibles con trombos en este estudio no angiográfico. Ateromatosis aórtica y coronaria. Ha reaparecido adenopatías mediastínicas y en el hilio izquierdo, de hasta 10 mm. También se observan adenopatías en la cadena mamaria izquierda. No se observan lesiones óseas traumáticas ni destructivas. Marcapasos en región pectoral superior izquierda, cables continuos con electrodos en aurícula y ventrículo derecho.

Impresión diagnóstica:
Signos de recidiva de la lesión neoplásica central en el lóbulo superior izquierdo. Aumento de tamaño de linfonodos hiliares izquierdas y mediastínicos. Leve derrame pleural izquierdo con engrosamiento y opacidades densas que impresionan en el contexto de su compromiso neoplásico secundario. Focos de vidrio esmerilado que sugiere cambios inflamatorios. Sin evidencias de tromboembolismo pulmonar actual Ateromatosis aortica y coronaria.